Tomografía computada de tórax

Hallazgos:
Árbol tráqueo-bronquial principal permeable. Aneurisma de aorta descendente con endoprótesis vascular desde la porción posterior del arco aórtico hasta nivel de T8. La dilatación alcanza hasta hiato diafragmático. La zona de mayor dilatación mide 55 mm. Pulmones hipoinsuflados. En comparación a estudio previo se observa persistencia de los múltiples focos de condensación con halo en vidrio esmerilado, de las bandas atelectásicas e imágenes nodulares, observándose disminución de dicho halo en vidrio esmerilado en la mayoría de las lesiones. Particularmente la lesión del segmento anterior del lóbulo superior derecho impresiona de mayor tamaño, con aparición de una cavitación en su interior. Leve derrame pleural bibasal. No se observa linfonodos mediastínicos aumentados de tamaño. Corazón de tamaño normal. Leve derrame pericárdico. Fracturas costales izquierdas consolidadas.

Impresión:
Persisten condensaciones multifocales en ambos campos pulmonares, una de ellas de mayor tamaño en el lóbulo superior y con aparición de cavitación en su interior. Han disminuido las opacidades en vidrio esmerilado. En el diagnóstico diferencial cabe mencionar una aspergilosis. Aneurisma de aorta descendente tratada con endoprotesis. Derrame pleural leve bilateral, de menor cuatía a derecha. Derrame pericárdico leve.